Descripción de hallazgos: Aorta y arteria pulmonar de calibre normal, permeables. No hay adenopatías mediastínicas hiliares ni supraclaviculares. Corazón de tamaño normal. Pequeño ganglio paracardíaco anterior, de 4 mm. Pulmones bien expandidos, sin masas ni signos de linfangitis, finas bandas de aspecto atelectásicas en ambas bases pulmonares. Vía aérea central permeable. No hay derrames pleural ni pericárdico. No hay nódulos o masas pulmonares.
Impresión: Sin evidencias de diseminación torácica.